TC de tórax

Hallazgos:
Árbol tráqueo-bronquial principal permeable. Grandes vasos mediastínicos de trayecto y calibre normal. Persisten conglomerados ganglionares en mediastino con áreas de necrosis en su interior. La mayor de 5,6 cm en su eje máximo. Este y los demás linfonodos no presentan cambios significativos en relación a examen previo del 02/05/2011 En el segmento lingular inferior se observa masa periférica que mide 3.1 cm en su eje máximo, de contornos irregulares y que contacta ampliamente con la superficie pleural. Enfermedad pulmonar difusa caracterizada por vidrio esmerilado y retículo intralobulillar, de predominio periférico. No se observa panal Nódulo cortical en lóbulo superior derecho de igual tamaño. Nódulo de 5 mm de diámetro en el segmento anterior del LSD No se observa derrame pleural ni pericárdico Corazón de tamaño normal. Lesión lítica en el arco anterior de la sexta costilla izquierda, sin variaciones.